Hallazgos:
Árbol traqueobronquial principal permeable. No se observan focos de condensación. Nódulo pulmonar de 6 mm en el segmento posterior del LSD (imagen 81). No se observa derrame pleural ni pericárdico Grandes vasos mediastínicos de calibre y trayecto normal. No se observan adenopatías mediastínicas. Corazón de tamaño normal. No se observan lesiones óseas torácicas destructivas

Impresión:
Nódulo pulmonar en el lóbulo superior derecho, de naturaleza indeterminada.